TOMOGRAFÍA COMPUTADA DE TÓRAX
HALLAZGOS: Arbol tráqueo bronquial principal permeable. Las opacidades difusas en vidrio esmerilado son similares en comparación con estudio previo. Los cambios fibróticos permanecen sin cambios. No se observan los focos de relleno alveolar peribronco vascular descritos en examen previo. Ya no se observa neumotórax a izquierda, con retiro del drenaje pleural ipsilateral. Persisten linfonodos hiliares y mediastínicos aumentados de tamaño, el mayor de ellos hasta 15 mm., de ubicación para-esofágica derecha. Grandes vasos mediastínicos sin cambios. Esqueleto óseo sin alteraciones.
IMPRESIÓN DIAGNÓSTICA: Enfermedad pulmonar intersticial difusa sin cambios significativos.